INFORME DE TC DE TÓRAX

HALLAZGOS:
Examen técnicamente adecuado, con buena opacificación de la arteria pulmonar y sus ramas. Defectos de llene central de ramas segmentarias derechas para el segmento basal lateral y para el segmentp basal posterior, las que determinan aumento focal de calibre de estos vasos compatibles con trombos de aspecto agudo. Tronco de la arteria pulmonar de 24 mm de diámetro. Cámaras cardiacas de tamaño conservado, con relación VD/VI < 1. Reflujo venoso por venas hepáticas. Grandes vasos mediastínicos sin alteraciones. No se observan linfonodos mediastínicos aumentados de tamaño. Superficies pleurales y pericardio sin alteraciones. Árbol traqueo-bronquial principal permeable. Pulmones adecuadamente insuflados, sin imágenes de condensación. Nódulo sólido basal lateral izquierdo de 19 mm Pequeñas bandas atelectásicas basal anterior izquierdas. Esqueleto torácico sin lesiones.

IMPRESIÓN:
Tromboembolía pulmonar segmentaria basal lateral y posterior derechas. Reflujo venoso por venas hepáticas lo que puede traducir sobrecarga ventricular. Nódulo basal lateral izquierdo de naturaleza indeterminada.. Pequeñas bandas atelectásicas basal anterior izquierdas.